Tomografía computada de tórax
Hallazgos: Arbol traqueo bronquial principal permeable. Tubo traqueal de posición baja con extremo distal a 5 mm de la carina. Disminución de opacidades en vidrio esmerilado del pulmón derecho, descritas en examen previo. Atelectasias subtotales, con bronquios permeables, de la lingula y ambos lóbulos inferiores, mas extensas que en estudio previo. Leve derrame laminar pleural bilateral mayor a izquierda. Corazón de tamaño normal. Multiples linfonodos mediastínicos de menos de 10 mm. Grandes vasos mediastínicos de trayecto y calibre conservados. Esqueleto torácico sin lesiones traumáticas ni infiltrativas. Catéter venoso central subclavio izquierdo con extremo distal en aurícula derecha. Sonda enteral con extremo distal avanzada hacia estómago. Glándula tiroides aumentada de tamaño. Nódulo del LTD con extensión intratorácica.
Impresión: Atelectasias bilaterales de predominio basal más extensas que en estudio previo. Derrame pleural bilateral laminar. Adenopatía mediastínica inespecífica, sin cambios.